Informe de TC de tórax
Hallazgos: Examen técnicamente adecuado, con buena opacificación de la arteria pulmonar y sus ramas. No se observan defectos de llene en el árbol arterial pulmonar compatibles con trombos. Tronco de la arteria pulmonar de 32 mm de diámetro, sin cambios respecto a estudio previo. Cámaras cardiacas de tamaño conservado, con relación VD/VI < 1. Grandes vasos mediastínicos de trayecto normal. No se observan linfonodos mediastínicos aumentados de tamaño. Superficies pleurales y pericardio sin alteraciones. Árbol traqueo-bronquial principal permeable. Pulmones adecuadamente insuflados, sin nódulos sospechosos. Persiste el extenso compromiso pulmonar que afecta todos los segmentos pulmonares, de menor extensión que en estudio anterior. Las opacidades pulmonares son de mayor densidad y han desarrollado engrosamiento intralobulillar reflejando patrón en “empedrado”, con pequeños focos aislados de condensación bibasales. No han aparecido nuevos focos de condensación. Esqueleto torácico sin lesiones.
Impresión: Examen sin evidencias de tromboembolismo pulmonar. Aumento de densidad y disminución de la extensión del compromiso pulmonar. Leve dilatación del tronco de la arteria pulmonar, sin cambios.